TC de tórax
Hallazgos: Tráquea y bronquios principales permeables. No se observa focos de condensación. Nódulo sólido de 6.4 mm en el segmento basal posterior del lóbulo inferior izquierdo (mide 5,5 mm en examen previo). Superficies pleurales y pericardio sin alteraciones. Corazón de tamaño normal. Grandes vasos mediastínicos de calibre y trayecto conservado. No se observan linfonodos mediastínicos aumentados de tamaño. Reservorio en pared torácica anterior izquierda con catéter con extremo en vena cava superior.
Impresión diagnóstica: Nódulo pulmonar del lóbulo inferior izquierdo de leve mayor tamaño respecto a examen previo. Resto del examen sin cambios significativos.